INFORME DE TC DE TÓRAX
HALLAZGOS: Opacidades reticulares difusas pulmonares bilaterales, con panalización de predominio periférico, posterior y en lóbulos inferiores, con respeto relativo de los senos costfrénicos posteriores, asociado a áreas de opacidad en vidrio esmerilado difusas, de predominio central. Árbol tráqueo-bronquial principal permeable. Bronquiectasias por tracción en todos los segmentos. No se observa derrame pleural. Corazón de tamaño normal. No hay derrame pericárdico. Grandes vasos mediastínicos de trayecto y calibre normal. Adenopatías mediastínicas, hiliares, subcarinales, pre y paratraqueales, de hasta 17 mm.
IMPRESIÓN DIAGNÓSTICA: Enfermedad pulomonar intersticial difusa con elementos de fibrosis. El componente difuso de vidrio esmerilado puede corresponder a manifestación de una fase acelerada de esta enfermedad. Si existe el antecedente de inmunosupresión, debe considerarse la sobreinfección por gérmen oportunista entre los diagnósticos diferenciales. Adenopatías hiliares y mediastínicas.